INFORME DE TC DE TÓRAX

DESCRIPCIÓN DE HALLAZGOS:
Árbol tráqueo-bronquial principal permeable. Grandes vasos mediastínicos de trayecto normal. La arteria pulmonar principal presenta un diámetro de 26 mm. Pulmones bien insuflados, sin imágenes de condensación. Bandas atelectásicas basales bilaterales. En el segmento anterior de LSD se observa un pequeño nódulo calcificado de 3 mm. No se observa linfonodos mediastínicos aumentados de tamaño. Linfonodo axilar de 12 mm. Corazón de tamaño normal. Derrame pleural laminar

IMPRESIÓN:
Pequeño nódulo de calcificado de aspecto benigno. Linfonodo axilar izquierdo levemente aumentado de tamaño.